Hallazgos: Árbol tráqueo-bronquial principal permeable. Grandes vasos mediastínicos de trayecto y calibre normal. Lobectomía media, atelectasias cicatriciales paramediastinicas en lóbulo superior e inferior derechas. Enfisema centrolobulillar en pulmón izquierdo. Leve derrame pericardico. Leve derrame pleural a derecha. No se observa linfonodos mediastínicos aumentados de tamaño. Corazón de tamaño normal.
Impresión diagnóstica: Lobectomía media, atelectasias cicatriciales paramediastinicas en lóbulo superior e inferior derechas, compatibles con secuela de neumonitis actínica. Leve derrame pericardico y pleural a derecha. Enfisema centrolobulillar en pulmón izquierdo.